Antecedentes clínicos de hemoptisis. Quiste hidatídico pulmonar operado. Hallazgos. Arterias pulmonares sin evidencia de tromboembolismo. La arteria pulmonar de calibre normal. Aorta permeable de calibre normal, sin flap de disección, hematoma parietal ni cambios inflamatorios perivasculares. Cavidad residual en segmento superior del lóbulo inferior derecho de 20 mm comunicada con bronquio subsegmentario, con engrosamiento de pared asimétrico, con mayor de grosor anterolateral, donde alcanza 6 mm. Esta cavidad contacta la cisura mayor y retrae discretamente el parénquima adyacente. Dilatación de arterias bronquiales e intercostales derechas hasta 3 mm, las arterias intercostales dilatadas cursan adyacentes a la lesión pulmonar antes descrita. Tráquea y bronquios de calibre normal, permeables. Banda atelectásica en el lóbulo inferior derecho. No se identifica áreas de condensación. No hay evidencia derrame pleural ni pericárdico. Corazón de tamaño normal. No se identifica adenopatías en mediastino. Pequeñas adenopatías hiliares derechas de hasta 8 mm. No se identifica lesiones óseas destructivas.

IMPRESIÓN:
Cavidad en el lóbulo inferior derecho, posiblemente residual postquirúrgica, comunicada con la vía aérea y con engrosamiento parietal asimétrico, lo que puede ser de origen inflamatorio. Leve dilatación de arterias bronquiales e intercostales derechas. Pequeñas adenopatías hiliares derechas.